Informe de TC de tórax
Hallazgos: Árbol traqueo-bronquial principal permeable. Pulmones adecuadamente insuflados, sin imágenes de condensación ni nódulos pulmonares mayores de 5 mm. Finas bandas atelectásicas subsegmentaria en la língula y lóbulo medio. Superficies pleurales y pericardio sin alteraciones. Corazón de tamaño normal. Grandes vasos mediastínicos de trayecto y calibre normales. No se observan linfonodos mediastínicos aumentados de tamaño. Esqueleto torácico sin lesiones. En las porciones visibles del abdomen se identifica esteatosis hepática.
Impresión: Examen de tórax sin hallazgos patológicos significativos. Esteatosis hepática.